Descripción de hallazgos:
Ascenso del hemidiafragma derecho. Vía aérea principal permeable. Engrosamiento bronquial difuso. No se observa imágenes de condensación. Nódulos pleuropulmonares calcificados en lóbulos superiores, benignos. No se observa nódulos pulmonares sospechosos. Quiste aéreo en la base pulmonar izquierda, que mide 19 mm. Corazón de tamaño normal. Pericardio sin alteraciones. Engrosamiento pleural focal en el segmento superior del lóbulo inferior izquierdo, levemente irregular. Pequeña calcificación pleural aislada en el segmento superior del lóbulo inferior derecho. No se observa derrame. Grandes vasos mediastínicos de calibre y trayectos conservados. Ateromatosis aórtica. No se observa adenopatías mediastínicas. Linfonodos paratraqueales superiores derechos calcificados. Pequeña hernia hiatal por deslizamiento. Hernias diafragmáticas posteriores con contenido adiposo. Esqueleto torácico sin lesiones de aspecto agresivo. Cambios degenerativos multisegmentarios.

Impresión:
Engrosamiento pleural focal izquierdo, de naturaleza indeterminada. Ateromatosis aórtica. Pequeña hernia hiatal.